Tomografía computada de tórax
Hallazgos: Examen técnicamente adecuado, con buena opacificación de la arteria pulmonar y sus ramas. No se observan defectos de llene de las arterias pulmonares, que sugieran trombosis. Tronco de la arteria pulmonar de 26 mm de diámetro. Cámaras cardiacas de tamaño conservado, con relación VD/VI < 1. Grandes vasos mediastínicos sin alteraciones. Mínima ateromatosis cálcica de la aorta No se observan linfonodos mediastínicos aumentados de tamaño. Superficies pleurales y pericardio sin alteraciones. Finas bandas atelectásicas basales derechas. Árbol traqueo-bronquial principal permeable. Esqueleto torácico sin lesiones. Marcapasos bicameral con electrodos proyectados a la aurícula derecha y ventrículo izquierdo.
Impresión diagnóstica: Examen sin evidencias de tromboembolismo pulmonar. Finas bandas atelectásicas basales derechas.